Tomografía computada de tórax
Hallazgos: Árbol traqueo-bronquial permeable. Pulmones adecuadamente insuflados, sin imágenes de condensación. Leve enfisema de predominio paraseptal y cicatrices pleurales apicales bilaterales, sin variación. Nódulo pulmonares derechos (Imagen 70 y 201) sin cambios significativos. Nódulo pulmonar izquierdo (imagen 167) sin cambios. No han aparecido nuevos nódulos pulmonares. Superficie pleural sin alteraciones. Linfonodo intracisural derecho, sin cambios. Corazón de tamaño normal, pericardio sin alteraciones Grandes vasos mediastínicos de trayecto y calibre normal. No se observa linfonodos mediastínicos, axilares ni cervicales inferiores aumentados de tamaño. No se identifican lesiones óseas traumáticas ni destructivas.
Impresión: Nódulos pulmonares de naturaleza indeterminada sin cambios. Enfisema pulmonar.